TOMOGRAFÍA COMPUTADA DE TÓRAX
DESCRIPCIÓN DE HALLAZGOS: Árbol traqueobronquial principal permeable. No se observa focos de condensación. En el lóbulo medio se observa un nódulo sólido ovalado que mide 7 mm. No se observa derrame pleural. Corazón de tamaño normal. Pericardio sin alteraciones. Grandes vasos mediastínicos de trayecto y calibre conservados. Placas de ateroma no calcificadas en aorta descendente. No se observan adenopatías mediastínicas. En el esqueleto torácico no se observa lesiones óseas traumáticas ni destructivas. Calcificación puntiforme mamaria derecha.
IMPRESIÓN DIAGNÓSTICA: Pequeño nódulo pulmonar del lóbulo medio, de naturaleza indeterminada. Ateromatosis aórtica.